Tomografía computada de tórax

Hallazgos:
Vía aérea principal permeable. Tubo endotraqueal con extremo aproximadamene 52 mm. de la carina. Atelectasia parcial de los lóbulos inferiores asociadas a moderado derrame pleural bilateral. No se observa neumotórax. Grandes vasos mediastínicos de trayecto y calibre conservado, con algunas placas de ateroma parietales aórticas y de tronco supraaórticos . En el territorio vascular pulmonar se observan defectos de llene segmentarios bilaterales compatibles con trombos. Focos de opacidades en vidrio esmerilado pulmonares bilaterales de predominio periférico y pequeñas áreas de relleno alveolar en la periferia del lóbulo superior derecho y lóbulo medio. Corazón de tamaño conservado. Leve derrame pericárdico. Imagen endoluminal excéntrica hipodensa en el lumen de la vena yugular interna izquierda. Catéter venoso subclavio derecho con extremo insinuado en aurícula derecha. Dos sonda enterales con extremo infradiafragmático. Foco de esclerosis en el cuerpo vertebral de T8.

Impresión diagnóstica:
Hallazgos compatibles con tromboembolismo pulmonar. Moderado derrame pleural bilateral asociada a atelectasia parcial en los lóbulos inferiores. Los focos de vidrio esmerilado descritos posiblemente están en el contexto de su TEP. Trombosis parcial de vena yugular interna izquierda. Leve derrame pericárdico. Ateromatosis cálcica aórtica y de troncos supraaórticos.